HALLAZGOS: Árbol traqueobronquial principal permeable. Se observan al menos cinco nódulos pulmonares presentes en estudio previo, actualmente de mayor tamaño, p.ej. el ubicado adyacente a la vena pulmonar inferior derecha (imagen 178). Actualmente mide 8 mm y en examen previo medía 6 mm. En nódulo ubicado en la língula superior (imagen 152). Actualmente mide 8 mm anteriormente medía 6 milímetros. no se identifican condensaciones. Escasas bandas atelectásicas subsegmentarias bilaterales. Escaso enfisema pulmonar centrolobulillar. Las superficies pleurales y pericardio sin alteraciones. Corazón de tamaño normal. Grandes vasos mediastínicos de calibre y trayecto conservado. Ateromatosis del cayado de la aorta. Adenopatías mediastínicas e hiliares izquierdas de hasta 10 mm, sin cambios significativos. Fractura no desplazada de aspecto agudo del séptimo arco costal derecho en su porción lateral, no visualizada en estudio previo, sin masa de partes blandas asociada ni lesiones líticas evidentes. Hallazgos. Fractura no desplazada de aspecto agudo en séptimo arco costal derecho. Nódulos pulmonares bilaterales de mayor tamaño en estudio previo compatibles con metástasis. Adenopatías mediastínicas e hiliares izquierdas. Leve ateromatosis aórtica.